HALLAZGOS: Cambios propios de cirugía de recambio aorta ascendente, con presencia de moderada cantidad de líquido en torno al tubo protésico, con respecto al estudio previo la cantidad de líquido ha aumentado levemente, el fino realce parietal permanece sin variación, y ya no se observa gas. Disección residual que compromete desde el arco distal, y todo el segmento visible de la aorta descendente torácica. Corazón de tamaño normal. Electrodos de monitorización epicárdica ingresando por epigastrio. No observo colecciones en relación a la esternotomía. Moderado derrame en el pericardio, mayor que en estudio previo, y con leve realce lineal de las hojas pericárdicas. Tráquea y grandes bronquios permeables, condensación atelectásica del lóbulo inferior izquierdo. Derrame pleural izquierdo moderado. Respecto tomografía previa (24 de octubre) ha disminuido derrame pleural y la atelectasia en las bases pulmonares.
IMPRESIÓN: Control de disección aórtica operada, que muestra que el líquido periaórtico de leve mayor cantidad, ya no se observan burbujas de gas. El derrame pericárdico ha aumentado levemente. El derrame pleural ha disminuido igual que la atelectasia y condensación parcial del lóbulo inferior izquierdo.